Tomografía computada de tórax

Hallazgos:
Árbol traqueo-bronquial principal permeable con escasa cantidad de contenido denso de aspecto filante compatible con secreciones. Pulmones moderadamente insuflados, con multiples opacidades irregulares bilaterales de aspecto reticular y distribución subpleural de predominio basal., algunas de ellas con tendencia a confluir formando focos de condensacion franca , la mayor de ellas en el segmento superior del LID. Aumento de tamaño de nódulos sólidos bilaterales de bordes espiculados, el mayor de ellos es pracisural derecho y mide 15 mm (Antes medía 8mm) Corazón de tamaño normal. Grandes vasos mediastínicos de trayecto y calibre normales. Los linfonodos mediastínicos e hiliares bilaterales han aumentado de tamaño; a modo de ejemplo, un linfonodo subcarinal que antes medía 10mm, actualmente mide 14mm. Esqueleto torácico sin lesiones. Reservorio de quimioterapia en región pectoral superior izquierda con extremo distal de catéter en Vena Cava Superior.

Impresión diagnóstica:
Enfermedad pulmonar intersticial sugerente de toxicidad secundaria a fármacos. Aumento de tamaño de nódulos pulmonares, linfonodos mediastínicos e hiliares bilaterales.